Hallazgos: Árbol Traqueo-bronquial principal permeable. Pequeños focos nodulares de condensación con centro hipodenso y opacidades centrolobulillares de configuración en árbol en brote en segmento anterior del lóbulo superior izquierdo, asociado a leve engrosamiento bronquial. También en bases pulmonares se observan pequeñas densidades nodulares centrolobulillares, algunas también tipo árbol en brote y pequeños focos nodulares de hasta 6 mm en ambos lóbulos inferiores y lóbulo medio. En base se asocian algunas densidades lineales subpleurales y tenue vidrio esmerilado. Pericardio fino. No se observa derrame pleural. Grandes vasos mediastínicos de calibre y trayecto conservados. Placas ateromatosas mixtas aórticas y calcificadas en arteria subclavia izquierda. Corazón de tamaño normal. Calcificaciones en el plano de la válvula aórtica y en vasos coronarios. No identifico linfonodos mediastínicos mayores de 10 mm. Esqueleto torácico sin lesiones de aspecto agresivo evidentes. Nódulos tiroideos bilaterales, con uno de mayor tamaño a izquierda de 32 mm.
Impresión: Focos nodulares de condensación y bronquiolitis infecciosa multifocales, con compromiso predominante en lóbulo superior izquierdo y lóbulos inferiores, que dado el antecedente corresponden a signos de TBC activa. Ateromatosis aortocoronaria y de vasos supraaórticos. Nódulos tiroideos.